Informe de TC de tórax

Descripción de hallazgos:
Examen técnicamente adecuado, con buena opacificación de la arteria pulmonar y sus ramas. No se observan defectos de llene en el árbol arterial pulmonar compatibles con trombos. Tronco de la arteria pulmonar de 27 mm de diámetro. Cámaras cardiacas de tamaño conservado, con relación VD/VI < 1. Grandes vasos mediastínicos sin alteraciones. No se observan linfonodos mediastínicos aumentados de tamaño. No se identifica derrame pleural. Pericardio sin alteraciones. Pulmones con opacidades parcheadas en vidrio esmerilado y condensaciones, bilaterales, de predominio periférico y en los lóbulos inferiores, algunas de ellas de morfología redondeada y asociada a leve engrosamiento reticular. Que compromete todo los lóbulos pulmonares y aproximadamente 50% parénquima pulmonar. No se identifican nódulos pulmonares mayores de 5 mm de diámetro. Árbol traqueo-bronquial principal permeable. Esqueleto torácico un cambio degenerativos.

Impresión diagnóstica:
Examen sin evidencias de tromboembolismo pulmonar. Neumonía multifocal con hallazgos altamente sugerentes de neumopatía por Covid 19.